Hallazgos: Árbol traqueo-bronquial principal permeable. No se identifican imágenes de condensación ni nódulos mayores 4 mm. Trombo de aspecto tumoral en vena cava inferior que se extiende hacia cefálico insinuándose en la aurícula derecha. Restantes vasos mediastínicos de calibre y trayecto normales. El tronco de la arteria pulmonar mide 28 mm. Pericardio y superficies pleurales sin alteraciones. Corazón de tamaño normal. No se identifican linfonodos mediastínicos aumentados de tamaño. Esqueleto torácico sin lesiones de aspecto infiltrativo ni destructivo evidentes. Estómago con cambios postquirúrgicos de bypass gástrico con herniación parcial al tórax.
Impresión diagnóstica: Trombo de aspecto tumoral en vena cava inferior, con extensión craneal insinuándose en aurícula derecha.